Informe de TC de tórax
Descripción de hallazgos: Árbol tráqueo-bronquial principal permeable. Como variante anatómica se observa salida de la arteria carótida común izquierda desde el tronco braquiocefálico izquierdo. Tronco de la arteria pulmonar mide 19 mm de diámetro. Aorta ascendente mide 31 mm de diámetro y la descendente 26 mm. Placas de calcio en aorta y arterias coronarias. Pulmones bien insuflados, sin imágenes de condensación. Nódulos pulmonares bilaterales (al menos 6) que miden entre 3 y 6 mm, el mayor de ellos en el segmento basal anteromedial del LII. Derrame pleural laminar izquierdo. Engrosamiento difuso y concéntrico de la pared del esófago torácico en el tercio inferior. A este nivel hay un endoprótesis que está rodeada por la lesión y diminuida de calibre en su extremo proximal, lo que se asocia a dilatación leve del esófago superior. Ganglios paraesofágicos aumentados de tamaño de hasta 21 mm, heterogéneos con el uso de contrraste. Adenopatías retrocrurales de hasta 13 mm de similares características. Corazón de tamaño normal. Leve derrame pericárdico.
Impresión: Engrosamiento parietal neoplásico del esófago distal. Disminución de calibre de la endoprótesis en su extremo proximal. Adenopatías periesofágicas y retrocrurales. Nódulos pulmonares bilaterales de aspecto indeterminado. Derrame pleural laminar izquierdo y leve derrame pericárdico. Ateromatosis aortica y coronaria.